Informe de TC de tórax

Descripción de hallazgos:
Tráquea y bronquios principales permeables. Numerosos nódulos pulmonares bilaterales, el de mayor tamaño a nivel de lóbulo medio mide 16 mm (imagen 68). Algunos de los nódulos pulmonares se encuentran parcialmente calcificados. Atelectasia cicatricial parcial del lóbulo superior derecho. Mediastino libres, sin adenopatías. Corazón y grandes vasos de calibre y trayecto conservados. No observo derrame pleural, ni pericárdico. En la estructura ósea no se observa lesión destructiva a nivel del tórax.

Impresión:
Numerosos implantes pulmonares, algunos parcialmente calcificados. Atelectasia cicatricial parcial del lóbulo superior derecho.